Tomografía computada de tórax
Hallazgos: Arbol traqueobronquial permeable Nódulo de 7 mm en el segmento apical del lóbulo superior derecho. Nódulo de 3 mm en el segmento posterior del lóbulo superior derecho. Nódulo de 9 mm en el segmento anterior del lóbulo superior derecho. Nódulo de 5 mm en el segmento lateral del lóbulo medio. Nódulo de 6 mm en el segmento basal lateral del lóbulo inferior izquierdo. Nódulo de 4 mm en el segmento basal lateral del lóbulo inferior izquierdo. Nódulo de 6 mm periférico en el segmento basal ántero-medial del lóbulo inferior izquierdo. No se observa linfonodos mediastínicos aumentados de tamaño. Placas calcificadas en las paredes aórticas. Cámaras cardiacas de tamaño normal. No se observa derrame pericárdico.
Impresión: Nódulos pulmonares bilaterales compatibles con metástasis. Ateromatosis calcica aortica.